INFORME DE TC DE TÓRAX
HALLAZGOS: Cambios postquirúrgicos en LSD, LID, la língula y en relación a nódulo paracisural izquierdo. Ya no se observa el nódulo del segmento anterior del LSD ni el nódulo del segmento superior del LID. Bandas de aspecto cicatricial en el ápice del pulmón izquiedo, en relación al material de sutura y bandas atelectásicas en língula y segmentos basales del LID. El nódulo calcificado adyacente al material de sutura apical izquierdo se mantiene estable. La opacidad nodular basal derecha ya no se observan. No se observa derrame pleural. El nódulo basal posterior del LII aumentado de tamaño, medía 4 mm y mide 7 mm en este control (imagen 177). Se hecho visible una pequeña opacidad de baja densidad de 3 mm (imagen 186). Árbol traqueo-bronquial principal permeable. Tenue engrosamiento difuso de las paredes bronquiales. Pulmones sin imágenes de condensación. No se identifica derrame pleural ni pericárdico. Corazón de tamaño normal. Grandes vasos mediastínicos de trayecto normal. Leve aumento de calibre del tronco de la arteria pulmonar. Ateromatosis aórtica. No se observa linfonodos mediastínicos aumentados de tamaño. Reservorio de quimioterapia en la región pectoral derecha con extremo distal en vena cava superior. Gran hernia diafragmática conocida, sin cambios, Esqueleto torácico sin lesiones infiltrativas. Fracturas costales antiguas consolidadas. Cambios degenerativos discovertebrales.
IMPRESIÓN DIAGNÓSTICA: Cicatrices quirúrgicas de metastasectomía. Control de nódulos pulmonares. Aumento de tamaño del nódulo del lóbulo inferior izquierdo. Nódulo en relación a las suturas apicales izquierdas, estable. Leve dilatación del tronco de la arteria pulmonar. Gran hernia diafragmática.